Hallazgos: Árbol traqueo-bronquial principal permeable. Pulmones adecuadamente insuflados, sin imágenes de condensación. Leve enfisema paraseptal en LM. Nódulo calcificado de 5 mm (imagen 119) en segmento posterior de LSD, benigno. Superficies pleurales y pericardio sin alteraciones. Corazón de tamaño aumentado a expensas del ventrículo izquierdo, el que presenta hipertrofia apical. Placas cálcicas de vasos coronarios. Tronco de arteria pulmonar con diámetro de 34 mm. Resto de grandes vasos mediastínicos de trayecto y calibre normales. Ateromatosis cálcica aórtica en todos sus segmentos y de vasos supraaórticos. No se observan linfonodos mediastínicos ni axilares aumentados de tamaño. Esqueleto torácico sin lesiones infiltrativas ni traumáticas evidentes. Adyacente a nivel de la quinta costilla derecha su arco posterior se observa una imagen ovalada extrapleural con densidad de partes blandas que mide aproximadamente 34 de por 20 mm, 7 dos sondas estructura adyacentes. Lesiones renales bilaterales hipodensas de aspecto quístico, la mayor a izquierda y mide 38 mm. Lesión esplénica hiperdensa de aspecto nodular, de 9 mm.
Impresión diagnóstica: Lesión intercostal derecha, probablemente de origen neural, se sugiere controlar. Examen sin evidencia de diseminación torácica de primario conocido. Dilatación leve del tronco arterial pulmonar. Cardiomegalia, hipertrofia apical del VI. Ateromatosis aorto-coronaria y de vasos supraaórticos. Lesiones quísticas renales bilaterales, y nódulo esplénico. Correlacionar con TC de abdomen y pelvis.